TOMOGRAFÍA COMPUTADA DE TÓRAX

HALLAZGOS:
Se logra adecuado contraste a nivel de arteria pulmonar y ramas segmentarias. No se observan defectos de llene sugerentes de trombos. Arteria pulmonar a nivel de la bifurcación de calibre normal. Arteria pulmonares principales prominentes. Cámaras cardiacas aumentadas de tamaño, la aurícula izquierda mide 51 mm de diámetro transverso. No hay desviación de septo y la relación VD/VI menor a 1. Grandes vasos mediastínicos de trayecto y calibre normal. Árbol tráqueo-bronquial principal permeable. Opacidades en vidrio esmerilado parcheadas bilaterales de predominio en ambos lóbulos superiores asocia a focos de relleno alveolar. Condensaciones y focos de relleno alveolar periféricas y posteriores en ambos campos pulmonares. Extensas áreas de reticulado periférico bilaterales, de distribución difusa y bilateral asociada a escasas bronquiolectasias por tracción. No se observa derrame pleural. No se observa linfonodos mediastínicos aumentados de tamaño.

IMPRESIÓN:
Examen negativo para tromboembolismo pulmonar. Áreas de vidrio esmerilado y focos de relleno alveolar de predominio en ambos lóbulos superiores según lo descrito, hallazgos que pueden estar en contexto de patología inflamatoria-infecciosa. Controlar. Enfermedad pulmonar intersticial difusa. Se sugiere controlar después de manejado el cuadro agudo para su mejor caracterización. Cardiomegalia.